TC de tórax
Hallazgos: Árbol traqueo-bronquial principal permeable. Pulmones poco insuflados, opacidades de predominio posterior y basal en vidrio esmerilado que son atribuibles a la falta de insuflación. No hay imágenes de condensación ni nódulos sospechosos. Superficies pleurales y pericardio sin alteraciones. Corazón de tamaño normal. Grandes vasos mediastínicos de trayecto y calibre normales. Catéter venoso subclavio derecho con extremo distal en vena cava superior. No se observa adenopatías mediastínicas. Esqueleto torácico sin lesiones traumáticas ni destructivas.
Impresión diagnóstica: Examen sin hallazgos de significado patológico.